TC de tórax
Descripción de hallazgos: Árbol traqueo-bronquial principal permeable. No se observa focos de condensación ni nódulos sospechosos. Atelectasias bibasales subsegmentarias basales posteriores, mayor a izquierda. Leve derrame pleural bilateral, mayor a izquierda. Derrame pericárdico moderado, espontáneamente hiperdenso y con discreto realce de las hojas pericárdicas . Corazón de tamaño aumentado a expensas del ventrículo izquierdo. El tronco de la arteria pulmonar mide 35 mm. Defectos de llene en ramas segmentarias del LID y algunas imagenes dudosas en ramas del LII. Grandes vasos mediastínicos de trayecto y calibre normal. Catéter venoso central yugular derecho con extremo distal en vena cava superior. No se observan linfonodos mayores de 10 mm. No se observan lesiones óseas traumáticas ni destructivas.
Impresión: Cardiomegalia con signos de hipertensión pulmonar. Tromboembolía pulmonar segmentaria. Derrame pericardico espontáneamente hiperdensa ¿hemopericardio? Derrame pleural bilateral. Atelectasias bibasales, mayor a izquierda.